Hallazgos:
Volúmenes pulmonares conservados. No se observan nódulos, masas ni imágenes de condensación. Se observa tenue engrosamiento intralobulillar periférico bilateral, inespecífico. No hay derrame pleural. Tráquea y bronquio fuente de calibre normal, permeables. Corazón levemente aumentado de tamaño con calcificaciones de las arterias coronarias descendente anterior y circunfleja. No hay derrame pericárdico. Calcificaciones en la válvula aórtica. Aorta torácica y arteria pulmonar de calibre normal con gruesas calcificaciones parietales en el arco aórtico y aorta descendente así como también en los troncos supraaórticos. No observo linfonodos mediastínicos mayores de 10 mm.

Impresión:
Leve cardiomegalia. Calcificaciones a nivel de la válvula aórtica. Ateromatosis cálcica aórtica y coronaria.